Tomografía computada de tórax
Hallazgos: Examen técnicamente adecuado, con buena opacificación de la arteria pulmonar y sus ramas. No se observan defectos de llene en el árbol arterial pulmonar compatibles con trombos. Tronco de la arteria pulmonar de 34 mm de diámetro. Corazón de tamaño aumentado, con relación VD/VI < 1. Grandes vasos mediastínicos sin alteraciones. Se observan linfonodos aumentados de tamaño, paratraqueales superiores derechos de hasta 15 mm, hiliares bilaterales de hasta 10 mm, paraesofagico de 15 mm. Superficies pleurales y pericardio sin alteraciones. Árbol traqueo-bronquial principal permeable. Pulmones hipoinsuflados, sin imágenes de condensación ni nódulos. Atelectasias subsegmentarias bibasales. Esqueleto torácico sin lesiones traumáticas ni infiltrativas evidentes.
Impresión: Examen sin evidencias de tromboembolismo pulmonar. Cardiomegalia, con signos de hipertensión pulmonar. Linfonodos mediastínicos en los lugares antes mencionados. Atelectasias bibasales subsegmentarias.